Tomografía computada de tórax
Hallazgos: Examen técnicamente adecuado, con buena opacificación de la arteria pulmonar y aorta. No se identifican estenosis o dilatación patológica de las aorta, arteria pulmonar ni de las ramas arteriales pulmonares. Placas de ateroma en la aorta descendente, no significativas. No se observan defectos de llene en el árbol arterial pulmonar compatibles con trombos. El tronco de la arteria pulmonar mide 20 mm de diámetro. Árbol traqueo-bronquial principal permeable. No se observa focos de condensación ni nódulos pulmonares. Superficie pleural y pericardio sin alteraciones. Corazón de tamaño normal. No se observan linfonodos mediastínicos aumentados de tamaño. Esqueleto torácico sin lesiones traumáticas ni infiltrativas evidentes.
Impresión: Examen sin hallazgos significativos.